Hallazgos: Adecuada opacificación de la arteria pulmonar y sus ramas. Defecto de llenado central en rama segmentaria basal posterior derecha y en rama para el segmento anterior del lóbulo superior derecho, compatibles con tromboembolismo pulmonar agudo. Tronco pulmonar de calibre dentro de rangos normales, mide 29 mm de diámetro transverso. Relación VD / VI menor a 1. Restantes grandes vasos del mediastino de calibre normal. Ateromatosis aortocoronaria. No se observan adenopatías mediastínicas. Leve derrame pleural bilateral, mayor a derecha. Vía aérea permeable. No se observan focos de condensación ni nódulos de aspecto sospechoso. Atelectasias bibasales.
Impresión: Tromboembolismo pulmonar segmentario derecho. No se observan signos de sobrecarga ventricular derecha. Derrame pleural bilateral, mayor la derecha. Ateromatosis aortocoronaria.